Tomografía computada de tórax
Hallazgos: Árbol traqueo-bronquial principal permeable. No se observan imágenes de condensación. Atelectasia subsegmentaria del segmento anterobasal del LII. Opacidades reticulares periféricas principalmente en segmentos superiores de lóbulos inferiores, con áreas de respeto subpleural y de las bases pulmonares, asociado a escaso vidrio esmerilado. Nódulos sólidos bilaterales de distribución azarosa, el de mayor tamaño mide 7 mm en el segmento basal lateral del LID, de aspecto y cantidad similar al examen anterior. Superficie pleural y pericardio sin alteraciones. Corazón de tamaño normal. Grandes vasos mediastínicos de trayecto y calibre normales. No se observan linfonodos mediastínicos mayores a 10 mm. Adenopatía hiliar derecha que mide 13 mm (medía 7 mm) Esqueleto torácico sin lesiones destructivas.
Impresión diagnóstica: Nódulos pulmonares bilaterales que pueden corresponder a implantes secundarios, sin cambios con respecto a examen anterior. Adenopatía hiliar derecha. Retículo basal posterior que puede corresponder a una enfermedad pulmonar intersticial inicial.